TOMOGRAFÍA COMPUTADA DE TÓRAX

HALLAZGOS:
Árbol traqueo bronquial principal permeable. Volumen pulmonar disminuido. Compromiso pulmonar difuso, caracterizado por aumento de la densidad en vidrio esmerilado, opacidades reticulares intralobulillares, interfases irregulares, abundantes bronquiectasias por tracción, alteraciones que tienen distribución preferentemente cortical, que afectan tanto lóbulos superiores como inferiores. Hay algunas áreas de panalización en los segmentos anteriores de ambos lóbulos superiores. En el mediastino se observa linfonodos aumentados de tamaño, en ubicación paratraqueal superior e inferior, subcarinal y en hilio pulmonar izquierdo. Aumento del tejido adiposo mediastínico con los caracteres de una lipomatosis. No observo derrame pleural. La arteria pulmonar se demuestra aumentada de tamaño hasta 33 mm.

IMPRESIÓN:
Enfermedad pulmonar difusa, con elementos de fibrosis. Signos de hipertensión pulmonar.